Hallazgos:
Tráquea y bronquios permeables. Al comparar con estudio anterior ha aumentado los signos de enfermedad pulmonar intersticial. Los focos de ocupación del espacio aéreo en la región superior han aumentado y se asocian a bronquiectasias por tracción. Estas alteraciones predominan en el pulmón izquierdo. En la regiones basales ha aumentado el reticulado, particularmente en el lado izquierdo, y se han agregado bronquiectasias por tracción y panalización. No se observan micronódulos ni signos de atrapamiento aéreo. En el lado izquierdo se observan algunos focos de aumento de atenuación en vidrio esmerilado, que puede reflejar algún grado de actividad. No se observan nódulos sospechosos No hay derrame pleural. Aorta torácica, cambios ateromatosos. Leve dilatación de la raíz aórtica. Aumento calibre del tronco de la arteria pulmonar mide 34 mm. Aterosclerosis coronaria. Corazón de tamaño normal. No se observan linfonodos mediastínicos o hiliares aumentados de tamaño.

Impresión:
Enfermedad pulmonar intersticial fibrosa asimétrica, mayor a izquierda, con signos de progresión al comparar con estudio anterior, y que con mayor probabilidad corresponde a una neumonía intersticial usual. Los focos fibrosos superiores son sospechosos de una fibroelastosis pleuropulmonar concurrente.